TC de tórax
Descripción de hallazgos: Árbol traqueo-bronquial principal permeable, con leve engrosamiento de las paredes de los bronquios subsegmentarios a derecha de menor magnitud que en examen previo. Han disminuido de densidad y extensión los focos de condensación y opacidades en vidrio esmerilado de distribución peribronquiales, visualizado en examen previo, persistiendo foco de condensación en el segmento apical del lóbulo superior derecho Atelectasias subsegmentarias del segmento superior del lóbulo inferior derecho y del segmento basal posterior y anterior, del lóbulo inferior izquierdo Opacidades reticulares subpleurales basales derechas, posiblemente en contexto de hipoinsuflación. No se observa derrame pleural ni neumotórax. Corazón de tamaño normal, con leve derrame pericárdico. Ateromatosis cálcica de las arterias coronarias. Grandes vasos mediastínicos de trayecto y calibre conservados. Persisten múltiples linfonodos prominentes cervicales y mediastínicos. Adenopatías axilares bilaterales. Espondilosis dorsal multisegmentaria.
Impresión: Disminución significativa de los focos de condensación y opacidades en vidrio esmerilado, persistiendo pequeño foco en el segmento apical del lóbulo superior derecho. Leve derrame pericárdico. Atelectasias subsegmentarias hacia los lóbulos inferiores. Adenopatías axilares bilaterales, de aspecto inespecífico. Ateromatosis cálcica arterias coronarias.